INFORME DE TC DE TÓRAX

DESCRIPCIÓN DE HALLAZGOS:
Árbol traqueo-bronquial principal permeable. Pulmones sin imágenes de condensación. Pequeñas zonas de engrosamiento intersticial en zonas apicales y en zonas periféricas basales bilaterales. Numerosos nódulos pulmonares (al menos 12), de diferentes tamaño, los de mayor tamaño corresponden a un nódulo de 8 mm aproximadamente ubicado en el segmento apical del LSD (imagen 37) y en el pulmón izquierdo a un nódulo de 6 mm ubicado en la língula (imagen 98). Superficies pleurales y pericardio sin alteraciones. Corazón de tamaño normal. Grandes vasos mediastínicos de trayecto y calibre normales. Placas de ateroma calcificadas en la aorta torácica y abdominal. No se observan linfonodos mediastínicos aumentados de tamaño. Esqueleto torácico sin lesiones traumáticas ni infiltrativas evidentes. En imágenes de abdomen superior se observan clips quirúrgicos en el lecho vesicular.

IMPRESIÓN:
Numerosos nódulos pulmonares bilaterales, que podrían corresponder a implantes secundarios. Ateromatosis aórtica.